HALLAZGOS: Examen limitado por artefactos de movimientos respiratorios, lo que limita la evaluación de ramas subsegmentarias en lóbulos inferiores. Se tiene un adecuado contraste de la arteria pulmonar y sus ramas. El tronco de la arteria pulmonar mide 3.1 cm de diámetro. No identifico defectos de llene sugerentes de trombo. Arbol traqueobronquial principal permeable. Focos de condensación en segmentos basales de lóbulos inferiores. Derrame pleural de leve a moderada cuantía bilateral. Leve derrame pericárdico. Aorta de calibre normal. No observo nódulos mediastínicos aumentados de tamaño. Esófago torácico impresiona levemente engrosado.
IMPRESIÓN: Examen negativo para tromboembolismo pulmonar. Leve derrame pericárdico. Focos de condensación bibasales asociado a derrame pleural.